Tomografía computada de tórax
Hallazgos: Examen con artefacto de movimiento, lo que limita la interpretación de las imágenes, con adecuada opacificación de la arteria pulmonar y sus ramas. En estas condiciones no se observan defectos de llene en el árbol arterial pulmonar principal y segmentario compatibles con trombos. Tronco de la arteria pulmonar de 29 mm de diámetro. Cámaras cardiacas de tamaño conservado, con relación VD/VI < 1. Grandes vasos mediastínicos de calibre normal. Placas ateromatosas calcificadas de la aorta torácica y abdominal, más prominente en el arco. Ateromatosis de arterias coronarias y stent en la arteria circunfleja. Adenopatía hiliar derecha de 14 mm y paratraqueal inferior derecha de 12 mm. Superficies pleurales y pericardio sin alteraciones. Árbol traqueo-bronquial principal permeable. Focos de relleno alveolar asociado a nódulos centrolobulillares algunos de ellos agrupados en árbol en brote de los segmentos basales del lóbulo inferior derecho y en menor magnitud en segmento basal posterior y lateral del lóbulo inferior izquierdo. Nódulo sub sólido de 5 mm apical derecho. Esqueleto torácico sin lesiones traumáticas ni infiltrativas evidentes. Cambios degenerativos de la columna dorsal. Imagen de aspecto quístico renal derecha. Vesícula moderadamente distendida, con un cálculo cálcico de 3 mm.
Impresión diagnóstica: Examen sin evidencias de tromboembolismo pulmonar. Focos de condensación, nódulos centrolobulillares y en árbol en brote en ambos lóbulos inferiores, de origen inflamatorio - infeccioso. Nódulo sub sólido apical derecho, posiblemente en contexto inflamatorio infeccioso. Adenopatías mediastínica e hiliar derecha, posiblemente de origen inflamatorio. Ateromatosis aórtica torácica y abdominal y de arterias coronarias. Colelitiasis.